Informe de TC de tórax
Descripción de hallazgos: Examen técnicamente adecuado, con buena opacificación de la arteria pulmonar y sus ramas. No se observa defectos de llene hipodensos en el árbol arterial pulmonar compatibles con trombos. Tronco de la arteria pulmonar de 33 mm de diámetro, asociado a aumento de calibre de las arterias segmentarias en relación a los bronquios adyacentes. Aumento del tamaño cardíaco a expensas de cavidades derechas, con una relación VD/VI < 1 y reflujo en la vena cava inferior. Derrame pericardico moderado - severo, sin evidente engrosamiento del pericardio. Grandes vasos mediastínicos de disposición normal.. No se observan linfonodos mediastínicos aumentados de tamaño. Superficies pleurales sin alteraciones. Árbol traqueo-bronquial principal permeable. Pulmones adecuadamente insuflados, sin imágenes de condensación. Discreto patrón en vidrio esmerilado difuso y algunos nódulos centrolobulillares. Atelectasias subsegmentarias bibasales. Esqueleto torácico sin lesiones traumáticas ni infiltrativas evidentes.
Impresión diagnóstica: Examen sin evidencias de tromboembolismo pulmonar. Signos de hipertensión pulmonar caracterizados por dilatación de las cavidades derechas, tronco de la arteria pulmonar y de ramas segmentarias pulmonares.Pequeños nódulos centrolobulillares. Derrame pericárdico moderado a severo. Atelectasias subsegmentarias bibasales.